TOMOGRAFÍA COMPUTADA DE TÓRAX

HALLAZGOS:
Vía aérea principal permeable. No se observan focos de condensación ni nódulos pulmonares mayores de 5 mm. Tenues opacidades en vidrio esmerilado en el segmento basal anterior del lóbulo inferior derecho. Fina banda atelectásica subsegmentaria a basal izquierda. No se observa derrame pleural. Grandes vasos mediastínicos permeables y de calibre normal. Corazón de tamaño normal, no se observa derrame pericárdico. Linfonodos mediastínicos de tamaño normal. Sin lesiones óseas de aspecto agresivo.

IMPRESIÓN DIAGNÓSTICA:
Tenues opacidades en vidrio esmerilado en el lóbulo inferior derecho, de posible etiología inflamatoria - Infecciosa. Fina banda atelectásica subsegmentaria basal izquierda.